Hallazgos: Tráquea y bronquios principales permeables. Traqueocele posterolateral derecho de 5 mm no complicado. Trazas de enfisema pulmonar centrolobulillar. No se observan focos de condensación ni nódulos pulmonares sospechosos. Atelectasia casi completa del lóbulo inferior derecho y atelectasias en banda del lóbulo inferior izquierdo. Moderado derrame pleural derecho con densidad de agua y algunas burbujas de gas, posiblemente secundarias a la punción; engrosamiento liso y realce de las hojas pleurales derechas hasta 4 mm. Catéter multipropósito con extremo en seno costofrénico posterior derecho. Corazón de tamaño normal. Calcificaciones coronarias. Tronco la arteria pulmonar mide 39 mm. Aorta ascendente, mide 43 mm. Ateromatosis cálcica aórtica y de vasos supraaórticos. Catéter reservorio de quimioterapia infraclavicular derecho con extremo en vena cava superior. No se observan linfonodos mayores de 10 mm. Esqueleto torácico sin lesiones traumáticas ni destructivas. Lesiones hipodensas hepáticas, una de ellas compatible con absceso.
Impresión diagnóstica: Moderado derrame pleural derecho, con algunos caracteres que sugieren exudado. Atelectasia del LID. Signos de hipertensión pulmonar. Dilatación de la aorta ascendente. Ateromatosis aortocoronaria.